Hallazgos: Examen técnicamente adecuado, con buena opacificación de la arteria pulmonar y sus ramas. No se observan defectos de llene en el árbol arterial sugerentes de trombo. Tronco de la arteria pulmonar mide 30,5 mm. Cámaras cardíacas de tamaño conservado con relación VD/VI menor a uno. Grandes vasos de trayecto conservado. Calcificaciones en aorta y coronarias. No se observan linfonodos mediastínicos. Superficies pleurales y pericardio sin alteraciones. Árbol tráqueo-bronquial principal permeable. Leve enfisema paraseptal bilateral mayor en ápices pulmonares y algunas imágenes de enfisema centrolobulillar también en el lóbulo superior derecho. No se observan imágenes de condensación ni nódulos sospechosos. Tiroides aumentada de tamaño a expensas de nódulo sólido vascularizado y con pequeñas calcificaciones ubicado en el lóbulo tiroideo derecho que mide 33 mm de diámetro. No se observan lesiones óseas traumáticas ni destructivas.
Impresión diagnóstica: Examen sin evidencias de tromboembolismo pulmonar actual. Tronco de la arteria pulmonar aumentado de calibre. Nódulo tiroideo de aspecto sospechoso, se sugiere estudio con ultrasonido. Ateromatosis aórtica coronaria.